Tomografía computada de tórax
Hallazgos: Examen limitado por artefacto de movimiento. Adecuada opacificación de la arteria pulmonar y sus ramas, la que se observa de calibre normal a nivel de su tronco principal. En relación a examen previo han disminuido de tamaño aquellos trombos de las arterias interlobares derecha e izquierda y del segmento antero superior izquierdo. Los restantes sin variación significativa. No se observa nuevas imágenes de tromboembolismo. Arbol traqueobronquial permeable, de calibre conservado. Tuboendotraqueal bien situado. Pulmones hipoinsuflados. Signos de hipoventilación bibasales. No se observan signos de neumotórax ni derrame pleural. Corazón de tamaño normal con relación ventrículo derecho-ventrículo izquierdo menor a 1 . Vía venosa subclavia izquierda con extremo en tronco venoso izquierdo. Sonda enteral plegada sobre si misma a nivel del esófago.
Impresión: Control de tromboembolismo pulmonar segmentario y subsegmentario bilateral, algunos de los trombos descritos han disminuido de tamaño respecto de examen previo.